TC DE TÓRAX

ANTECEDENTES:
Eosinofilia. Sospecha de triquinosis.

DESCRIPCIÓN DE HALLAZGOS:
Tráquea y bronquios: Permeables y de calibre conservado. Parénquima: Sin focos de condensación o nódulos mayores de 5 mm. Mínimo reticulado posterior bilateral. Pleura: Calcificaciones aisladas en la superficies pleurales superiores. Arteria pulmonar de calibre conservado. Aorta torácica: Dilatación de la raíz, mide 40 mm. El resto de la aorta de calibre normal. Placas de ateroma en la aorta descendente. Escasas calcificaciones en arterias coronarias. Corazón de tamaño normal. Linfonodos hiliares y mediastínicos levemente aumentados de tamaño, de hasta 12 mm. Adenopatías intrapulmonares. Ganglios de las cadenas mamarias y paracardíaco levemente aumentados de tamaño. Esófago normal. Estructura ósea: Foco de enostosis en T4. Pared torácica: Adenopatías axilares y cervicales inferiores bilaterales, homogéneas y bien definidas de hasta 18 mm. Tiroides normal.

IMPRESIÓN:
Adenopatías mediastínicas, hiliares, axilares y cervicales inferiores.